TC de tórax
Descripción de hallazgos: Árbol traqueao-bronquial principal permeable. Leve reticulo y vidrio esmerilado bilateral periférico sin evidente imágenes de fibrosis. No se identifican nódulos de aspecto sospechoso. Trazas de enfisema en el lóbulo superior derecho y segmento superior del lóbulo inferior izquierdo. Leve derrame pleural bilateral sin signos de tabicación. No se identifica derrame pericárdico. Corazón de tamaño normal. Grandes vasos mediastínicos de trayecto y calibre conservados. Dudosa trombosis de la vena subclavia derecha cercana a su unión con la yugular interna. Trombosis parcial de la vena yugular interna derecha. Venas cava superior con estenosis distal donde alcanza un diámetro no mayor de 9 mm y extensa circulación colateral por la pared y el mediastino hacia la vena cava inferior. Vena inominada, yugular interna izquierda y subclavia izquierda permeables. No se identifican linfonodos mayores de 10 mm. No se observan lesiones óseas de aspecto agresivo. Bocio difuso que se extentiende hacia intratóracico. Edema subcutáneo superior.
Impresión diagnóstica: Trazas de enfisema pulmonar. Derrame pleural bilateral. Trombosis de aspecto reciente de vena yugular interna derecha. Estenosis de la vena cava superior en su región distal. Dudosa trombosis de vena subclavia derecha. Bocio difuso.